TC de tórax

Antecedentes clínicos:
Control nódulos pulmonares.

Hallazgos:
Tráquea y bronquios principales permeables. Nódulo pulmonar periférico aplanado de 5 MM (64 mm3) mm en el LSD (imagen 100) sin cambios Nódulo pulmonar inferior izquierdo de 6 mm (108 mm3) (imagen 195), sin cambios. No han aparecido otros nódulos. No se observa derrame pleural. Corazón de tamaño normal. Pericardio sin alteraciones. Grandes vasos mediastínicos de trayecto y calibre normales. No se observan linfonodos mediastínicos aumentados de tamaño. Esqueleto torácico sin lesiones.

Impresión:
Nódulos pulmonares estables.